DESCRIPCIÓN DE HALLAZGOS: La opacidad nodular del segmento antero-medial del lóbulo inferior izquierdo, no presenta cambios en su morfología, tamaño ni densidad. Se observó también un pequeño nódulo en el segmento lateral del lóbulo medio que mide 3 mm. y no presenta cambios desde febrero del 2008. No se observan otras imágenes nodulares, focos de condensación ni signos de enfermedad intersticial. En el mediastino los grandes vasos presentan configuración y calibre normal. Corazón de tamaño conservado. Linfonodos mediastínicos de tamaño normal. Esteatosis hepática como hallazgo incidental.
IMPRESIÓN: Opacidad nodular basal izquierda sin cambios al comparar con estudios anteriores. Pequeño nódulo visible en el lóbulo medio que tampoco presenta cambios desde el año 2008.